TC de tórax
Descripción de hallazgos: Tráquea y bronquios fuentes permeables. Grandes vasos mediastínicos de calibre y trayecto conservado. Pulmones adecuadamente insuflados. Los nódulos pulmonares observados en estudios previos permanecen estables. El nódulo de mayor tamaño se ubica en lóbulo medio y mide 9 mm, sin cambios. Han aparecido nuevas opacidades nodulares mal definidas peribronquiales y periféricas en segmento apical y anterior del lóbulo superior derecho, y en lóbulo medio que podrían estar en el contexto inflamatorio-infeccioso. Corazón de tamaño conservado. Pericardio sin alteraciones. No se observan linfonodos mediastínicos aumentados de tamaño. En ventana ósea no se observan lesiones. Superficies pleurales sin alteraciones.
Impresión diagnóstica: Nódulos pulmonares sin cambios. Opacidades nodulares en lóbulo superior y medio derecho que pueden estar en un contexto inflamatorio-infeccioso. Se sugiere controlar.